TC de tórax

Hallazgos:
Los pequeños nódulos ubicados en el lóbulo medio y segmento ántero-medial del lóbulo inferior izquierdo no presentan variaciones. No se observa aparición de otros nódulos. No se visualiza focos de condensación ni signos de enfermedad intersticial. Grandes vasos de configuración y calibre conservado. Corazón de tamaño normal. No se observa linfonodos hiliares o mediastínicos aumentados de tamaño.

Impresión diagnóstica:
Control nódulos pulmonares sin cambios al comparar con estudio previo.